TC de tórax

Descripción de hallazgos:
Adecuado contraste de la arteria pulmonar y sus ramas, sin identificarse defectos de llene sugerentes de trombos. El tronco arterial pulmonar de calibre normal, mide 25 mm. Corazón de tamaño normal, no se observa derrame pericárdico. Aorta torácica permeable y de calibre normal, sin flap de disección ni placas ateromatosas significativas. No se observa adenopatías ni derrame pleural. Bocio a expensas del lóbulo tiroideo izquierdo, que presenta una masa heterogénea de 55 mm, que se extiende al mediastino superior. Vía aérea principal permeable. No se observa focos de condensación. Nódulo pulmonar de 5 mm en el segmento apical del lóbulo superior derecho (imagen 50). No se observa nódulos de carácter sospechoso. Esqueleto torácico sin lesiones de carácter agresivo.

Impresión:
Sin evidencia tromboembolismo pulmonar. Bocio nodular endotorácico.